Tomografía computada de tórax

Hallazgos:
Árbol traqueobronquial permeable con secreciones adheridas a la tráquea. Atelectasias subsegmentarias en el lóbulo inferior derecho y casi completa del lóbulo inferior izquierdo, asociada con áreas de atenuación en vidrio esmerilado. No se observan nódulos mayores de 5 mm. Derrame pleural bilateral leve, mayor a izquierda, sin signos de loculación. Grandes vasos mediastínicos de calibre conservado. Catéter venoso central derecho con extremo distal en vena cava superior. Corazón de tamaño normal, pericardio sin alteraciones. Sonda de alimentación con extremo distal en el estómago. No se observan linfonodos mediastínicos aumentados de tamaño. Pequeños nódulos tiroideos bilaterales. No se observan lesiones óseas destructivas en el esqueleto torácico. Espondilosis dorsal.

Impresión:
Imágenes de consolidación de aspecto atelectásico en ambas bases pulmonares. Derrame pleural bilateral y algunos signos de congestión. Pequeños nódulos tiroideos bilaterales.